TC de tórax
Hallazgos: Examen técnicamente adecuado, con buena opacificación de la arteria pulmonar y sus ramas. No se observan defectos de llene evidente en el árbol arterial pulmonar compatibles con trombos. Tronco de la arteria pulmonar de 25 mm de diámetro. Cámaras cardiacas de tamaño conservado, con relación VD/VI < 1. Aorta de calibre normal. Adenopatías hiliares derechas y nódulos pulmonares impresionan sin cambios significativos. Leve derrame pleural derecho, de mayor cuantía en relación al estudio previo. Ha aparecido leve derrame pleural izquierdo. Pericardio sin alteraciones. Árbol traqueo-bronquial principal permeable. Pulmones hipoinsuflados, sin focos de condensación. Atelectasia parcial del lóbulo inferior derecho y atelectasias subsegmentarias bilaterales. El resto del examen impresiona sin variaciones significativas en relación al estudio anterior.
Impresión diagnóstica: Examen sin evidencias de tromboembolismo pulmonar. Ha aumentado levemente el derrame pleural derecho, y ha aparecido leve derrame pleural izquierdo. Los restantes hallazgos descritos en examen previo, no presentan cambios significativos a consignar.